Informe de TC de tórax
Descripción de hallazgos: Vía aérea principal permeable, con algunas secreciones en la tráquea y bronquio fuente derecho. No se observa focos de condensación ni nódulos pulmonares sospechosos. Nódulo de 5 mm paracisural derecho, que puede corresponder a linfonodo intrapulmonar. Tenues densidades en vidrio esmerilado centrales en el lóbulo superior derecho, inespecíficas. No se observa derrame pleural. Grandes vasos del mediastino permeables y de calibre conservado. Corazón de tamaño normal. Calcificaciones en arterias coronarias. No se observa derrame pericárdico. Tejido con densidad de partes blandas que compromete el mediastino anterior izquierdo y el mediastino medio, de límites poco definidos, contacta las estructuras vasculares y bronquiales adyacentes, el esófago y el pericardio anterior, sin determinar efecto de masa sobre ellas, se acompaña de algunos linfonodos cervicales inferiores y mediastínicos aumentados de tamaño hasta 31 mm en la región cervical inferior izquierda. No se identifica adenopatías axilares. Pequeños linfonodos retropectorales izquierdos. Esqueleto torácico sin lesiones destructivas.
Impresión: Tejido con densidad partes blandas mediastínico y algunas adenopatías cervicales inferiores izquierdas y mediastínicas,, posiblemente en contexto linfoproliferativo. Ateromatosis coronaria.